TC de tórax
Hallazgos: Examen técnicamente adecuado, con buena opacificación de la arteria pulmonar y sus ramas. No se observa defectos de llenado en el árbol arterial pulmonar compatibles con trombos. Tronco de la arteria pulmonar de calibre normal, mide 28 mm de diámetro. Cámaras cardiacas de tamaño conservado, con relación VD/VI < 1. Pericardio sin alteraciones. Catéter venoso central derecho de inserción periférica, con extremo distal en aurícula derecha, en relación a éste, se observa un defecto de llenado redondeado hipodenso. Se ha instalado un catéter venoso central izquierdo, de inserción periférica, con extremo distal insinuado en vena cava superior. Grandes vasos mediastínicos de calibre conservado. No se observan linfonodos mediastínicos aumentados de tamaño. Linfonodos hiliares izquierdos calcificados. Ha aparecido leve derrame pleural a derecha y moderado a izquierda, con densidad de agua. Árbol traqueo-bronquial principal permeable. Cánula de traqueostomía bien posicionada. No observa foco de condensación. Aumento de atenuación en vidrio esmerilado de forma difusa, afectando a todos los lóbulos, con predominio en las zonas posteriores. Nodulillos periféricos en lóbulos superiores aislados, inespecíficos. Atelectasia parcial de lóbulos inferiores. Esqueleto torácico sin lesiones de aspecto agresivo. Sonda enteral avanzada a estómago.
Impresión: Examen sin evidencias de tromboembolismo pulmonar. Posible trombo en aurícula derecha, en relación a catéter. Derrame pleural bilateral, mayor a izquierda. Vidrio esmerilado difuso bilateral, inespecífico.